INFORME DE TC DE TÓRAX
HALLAZGOS: Examen técnicamente adecuado, con opacificación de la arteria pulmonar y sus ramas principales, siendo evaluables hasta nivel segmentario.No se observan defectos de llene hipodensos que sugieran tromboembolismo. Tronco de la arteria pulmonar de 21 mm de diámetro. Cámaras cardiacas de tamaño conservado, con relación VD/VI menor 1. Grandes vasos mediastínicos de disposición normal.. No se observan linfonodos mediastínicos aumentados de tamaño. Superficies pleurales y pericardio sin alteraciones. Árbol traqueo-bronquial principal permeable. Pulmones adecuadamente insuflados, sin imágenes de condensación ni nódulos sospechosos. Cambios postquirúrgicos en columna toráxica.
IMPRESIÓN: Examen sin evidencias de tromboembolismo pulmonar.